TC de tórax
Descripción de hallazgos: Árbol tráqueo-bronquial principal permeable. Grandes vasos mediastínicos de trayecto tortuoso y calibre normal. Pulmones bien insuflados, sin imágenes de condensación. Moderado enfisema paraseptal y en menor cuantía centrolobulillar bilateral de predominio lóbulos superiores. Pequeños nódulos pulmonares menores de 4 mm, algunos calcificados. No se observa derrame pleural. Ganglio hilar izquierdo calcificado de 7 mm. Corazón de tamaño aumentado. Placas de ateroma calcificado en arco aórtico, coronarias y algunos vasos supra aórticos. Se observan placas irregulares y de aspecto ulceradas a nivel de aorta abdominal. Esqueleto óseo con cambios degenerativos multisegmentarios. Nódulo tiroideo izquierdo de 11 mm. Lesión de aspecto quística renal derecha.
Impresión: Enfisema pulmonar bilateral. Ateromatosis cálcica aórtico coronarias. Nodulo tiroideo ,.